Tomografía computada de tórax
Hallazgos: Árbol tráqueo-bronquial principal permeable con calcificaciones parietales en paredes de la tráquea, bronquios principales, lobares y segmentarios. Se observan opacidades lineales de aspecto cicatricial en segmento ápico-posterior, lingular inferior y basal ántero-medial del pulmón izquierdo, asociado a bronquiectasias y bronquiolectasias. Múltiples imágenes de contornos lisos, algo lobulados con densidad cálcica, en ambos pulmones, predominando en el izquierdo. El mayor de ellas mide 14 mm y se encuentra en el LSD Se evidencia patrón en mosaico principalmente en ambos lóbulos inferiores, que al analizar el examen en espiración puede estar en el contexto de enfermedad de la via aérea pequeña. Nódulo en el segmento apical del lóbulo con componente subsólido (centro sólido), con periferia en vidrio esmerilado de 4 mm (imagen 24). Nódulo de 5 mm en el lóbulo inferior derecho (imagen 101). Superficies pleurales y pericardio sin alteraciones. Corazón de tamaño normal. Grandes vasos mediastínicos de trayecto y calibre normales. El arco aórtico y aorta descendente con placas de ateroma. Calcificación en la zona más proximal de la arteria subclavia derecha. No se observan linfonodos mediastínicos mayores de 10 mm. Esqueleto torácico sin lesiones traumáticas ni infiltrativas evidentes.
Impresión: Secuelas de TBC mayor en el LSI. Granulomas calcificados bilaterales. Cambios obstructivos de la vía aérea distal que impresiona corresponder a signos de una bronquiolitis obliterativa. Pequeños nódulos de naturaleza indeterminada, uno de ellos del LSD subsólido.